Tomografía computada de tórax
Descripción de hallazgos: Árbol tráqueo-bronquial principal permeable. No se aprecia imágenes de condensación. Bandas atelectásicas bibasales y en lóbulo medio. Pequeños nódulos pulmonares bilaterales menores de 3 mm, sin variaciones respecto a exámenes previos. No se observa nuevos nódulos. No se observa derrame pleural. Grandes vasos mediastínicos de calibre y trayecto normales. Cavidades cardíacas de tamaño conservado. Calcificaciones en arterias coronarias. Aparente origen anómalo de arteria coronaria derecha desde seno de Valsalva izquierdo. Linfonodos mediastínicos de tamaño normal. Bocio nodular con pequeña extensión al mediastino superior, sin cambios. Catéter venoso subclavio derecho con extremo distal insinuado en vena cava superior.
Impresión diagnóstica: Examen sin variaciones significativas respecto a estudios previos.